Tomografía computada de tórax
Hallazgos: Tráquea y bronquios permeables, de calibre conservado. Leve enfisema paraseptal visible en los lóbulos superiores. No se observan focos de condensación. Leve reticulado subpleural basal derecho. Pequeños nódulos pulmonares no mayores de 3 mm, algunos de los cuales corresponden a secreción en la vía aérea. No se observa derrame pleural. Grandes vasos del mediastino de trayecto y calibre conservado. Ateroesclerosis aórtica. Corazón de tamaño normal. No se observan adenopatías hiliares o mediastínicas. No se observan lesiones óseas agresivas.
Impresión diagnóstica: Leve enfisema pulmonar. Pequeños nódulos pulmonares, con mayor probabilidad un hallazgo benigno. Ateroesclerosis aórtica.